TC de tórax
Hallazgos: No se observan defectos de llene en el árbol arterial pulmonar compatibles con trombos. Tronco de la arteria pulmonar de 26 mm de diámetro. Cámaras cardiacas de tamaño conservado, con relación VD/VI < 1. Grandes vasos mediastínicos sin alteraciones. Linfonodos subcarinales aumentados de tamaño de hasta 12mm de diámetro menor. Superficies pleurales y pericardio sin alteraciones. Árbol traqueo-bronquial principal permeable. Opacidades en vidrio esmerilado, algunas de aspecto nodular peribronquiales, y focos de condensación bibasales, mayor a izquierda y en la língula. Opacidades reticulares subpleurales, bilaterales, posteriores, que podrían estar en contexto de hipoventilación. Se observa un nódulo sólido con halo en vidrio esmerilado de 7mm en la língula (imagen 147). Esqueleto torácico sin lesiones traumáticas ni infiltrativas evidentes. Pequeñas lesiones osteolíticas en el cuerpo vertebral de D1 y en los elementos posteriores de D2 de aspecto inespecífico. Hígado de tamaño normal, con múltiples lesiones hipodensas que podrían corresponder a hamartomas.
Impresión: Examen sin evidencias de tromboembolismo pulmonar. Focos de condensación-atelectasia con opacidades en vidrio esmerilado bibasales, mayor a izquierda, y en la língula. Nódulo sólido con halo en vidrio esmerilado en la língula que se sugiere controlar. Pequeñas lesiones osteolíticas en el cuerpo vertebral de D1 y en los elementos posteriores de D2 de aspecto inespecífico, correlacionar con antecedentes y controlar.